Tomografía computada de tórax
Hallazgos: Árbol traqueo bronquial principal permeable. No se identifican imágenes de condensación ni nódulos de aspecto sospechoso. Imágenes lineales en segmentos basales posterior y lateral del LID, con ligera retracción del parénquima adyacente, que impresiona de aspecto residual. Imágenes hipodensas de aspecto enfisematoso aisladas en segmento apical y posterior del LSD. Derrame pleural derecho laminar. Pericardio sin alteraciones. Corazón aumentado de tamaño, con crecimiento de cavidades ventriculares e índice de relación VD/VI mayor a 1. Ateromatosis coronaria. Grandes vasos mediastínicos de calibre y trayecto normales. Calcificaciones parietales de aorta y tronco supraaórticos. No se observan linfonodos mediastínicos aumentados de tamaño. Glándula tiroides aumentada de tamaño. Esqueleto torácico sin lesiones óseas traumáticas ni destructivas de aspecto agresivo.
Impresión diagnóstica: Cardiomegalia asociado a signos de sobrecarga ventricular derecha. Ateromatosis aorto-coronaria. Derrame pleural derecho laminar. Bocio tiroideo.